Informe de TC de tórax

Hallazgos:
Tubo traqueal a 48 mm de la carina. Oclusión hipodensa del lumen del bronquio para el lóbulo inferior izquierdo, que se encuentra completamente atelectásico. Derrame pleural bilateral leve, mayor a izquierda. No se observaron focos de condensación ni nódulos sospechosos. Dilatación de la aorta ascendente hasta 45 mm. Calcificaciones parietales aórticas y en troncos supraaórticos. Corazón de tamaño normal, prótesis valvular aórtica. Extensas calcificaciones en arterias coronarias, no se observa derrame pericárdico. No se observaron adenopatías. Catéteres centrales bilaterales en vena cava superior. Lesiones focales hepáticas hipodensas de aspecto quístico. Sin lesiones óseas de carácter agresivo. Alambres de esternotomía continuos. Electrodos epicárdicos.

Impresión:
Atelectasia del lóbulo inferior izquierdo, con obstrucción bronquial, posiblemente por secreciones. Leve derrame pleural bilateral mayor a izquierda. Ateromatosis aortocoronaria. Dilatación de aorta ascendente.